INFORME DE TC DE TÓRAX
HALLAZGOS: Árbol tráqueo-bronquial principal permeable. Pulmones bien insuflados. Condensación atelectásica del lóbulo inferior izquierdo. Derrame pleural bilateral, mínimo a derecha. A izquierda de de moderada cuantía y se dispone mediante multiples lóculos con algunas burbujas de gas, el de mayor tamaño de 9 cm en la base. No se observa linfonodos mediastínicos aumentados de tamaño. Corazón de tamaño normal. Grandes vasos mediastínicos de trayecto y calibre normal.
IMPRESIÓN DIAGNÓSTICA: Derrame pleural bilateral complicado, multiloculado a izquierda. Atelectasia lobar inferior izquierda.